Tomografía computada de tórax

Hallazgos:
Vía aérea principal permeable. Derrame pleural derecho leve y moderado a izquierda. Atelectasia parcial del lóbulo inferior derecho y casi completa del lóbulo inferior izquierdo. No se observa neumotórax. Grandes vasos mediastínicos permeables y de calibre normal. No se observa trombos en la circulación arterial pulmonar principal, hematomas ni flap de disección aórtica. Orígenes de los troncos supraaórticos permeables. Corazón de tamaño conservado. No se observa derrame pericárdico. Linfonodos mediastínicos de tamaño normal. Catéter yugular izquierdo con extremo distal insinuado vena cava superior. Sonda enteral que asciende en el esófago distal, con su extremo distal en el tercio superior del esófago. Esqueleto torácico sin lesiones destructivas.

Impresión:
Derrame pleural leve a derecha y moderado a izquierda, con atelectasia de los lóbulos inferiores. Sonda enteral mal posicionada.